Tomografía computada de tórax
Hallazgos: Árbol tráqueo-bronquial principal permeable. Pulmones bien insuflados, sin sombras de condensación ni nódulos. Linfonodo paracisural plano de 3 mm en segmento de superior del lobulo inferior derecho No se observa derrame pleural. No se observa linfonodos mediastínicos aumentados de tamaño. Corazón de tamaño normal. Grandes vasos mediastínicos calibre de y trayecto normal. Nódulo tiroideo ístmico de 6 mm.
Impresión: Nódulo tiroideo Resto del examen sin hallazgos de significado patológico